Descripción de hallazgos: Árbol tráqueo-bronquial principal permeable. Opacidades irregulares de ambos lóbulos superiores de aspecto cicatricial y foco de relleno alveolar en el LSI. Se asocia a múltiples opacidades nodulares centrolobulillares bilaterales, algunas de ellas con un patrón en árbol en brote de predominio en lóbulos superiores. Patrón en vidrio esmerilado bilateral parcheado, de predominio perihiliar y peribroncovascular, con algunas áreas de respeto periférico sin engrosamiento septal Enfisema centrolobulillar y paraseptal. Bula en el LII de hasta 4 cm. Linfonodos mediastinicos aumentados de tamaño, los de mayor tamaño son paratraqueales superiores e inferiores, sin evidente necrosis. Grandes vasos mediastínicos de trayecto y calibre normal. Corazón de tamaño normal. Placas de ateroma calcificados aorticos y coronarias. Cateter venoso central con extremo distal en vena cava superior. Nódulo suprarrenal izquierdo de 5.4 x 3.5 cm.
Impresión: Hallazgos tomográficos sospechosos de secuelas de TBC con signos de reactivación (opacidades centrolobulillares y en árbol en brote) El patrón en vidrio esmerilado asociado debe hacer plantear la posibilidad de un germen oportunista o viral intercurrente. Enfisema de predominio paraseptal. Ateromatosis aortica y coronaria. Nódulo suprarrenal izquierdo.